TC DE TÓRAX
HALLAZGOS: Examen técnicamente adecuado, con buena opacificación de la arteria pulmonar y sus ramas. No se observan defectos de llene en el árbol arterial pulmonar de aspecto agudo compatibles con trombos. Persisten imágenes de densidad de partes blandas hiliares en relación a las arterias lobares y segmentarias para los segmentos inferiores de ambos pulmones, excéntricas, con aspecto de trombos crónicos. Tronco de la arteria pulmonar de 22 mm de diámetro. Cámaras cardiacas de tamaño conservado, con relación VD/VI < 1. Calcificaciones de ambas arterias coronarias, sin cambios significativos. Grandes vasos mediastínicos sin alteraciones. Reservorio de quimioterapia por sobre músculo pectoral mayor izquierdo con catéter cuyo extremo distal se encuentra en la aurícula derecha. Adenopatías subcarinales e hiliares bilaterales sin cambios significativos. Leve engrosamiento pleural bibasal asociado a algunas calcificaciones ya visibles en el estudio anterior, una de ellas diafragmática. No se observa derrame pleural Árbol traqueo-bronquial principal permeable. Discreto engrosamiento bronquial lobar y segmentario bilateral. No se observan imágenes de condensación. Pequeños nódulos centrolobulillares del segmento posterior y apical del lóbulo superior derecho y del segmento medial del lóbulo medio. Bandas atelectásicas biapicales. Se observan algunos nódulos mayores de 4 mm: Nódulo de base pleural en el segmento superior del LID de 7 mm, imagen 165, sin cambios. Nódulo de 5 mm 11 en el del segmento apical del lóbulo superior derecho imagen 73. Nódulo de 7 mm de base pleural del segmento superior del lóbulo inferior izquierdo, sin cambios, imagen 141. Nódulo de 5 mm de base pleural del segmento basal lateral del LII, sin cambios, imagen 230. Oclusión de la vena subclavia derecha proximal, de aproximadamente 20 mm de longitud, con formación de múltiples colaterales en región toraco axilar. Persisten focos escleróticos de la columna dorsal, sin cambios significativos No se observa riñón izquierdo. Clips quirúrgicos en la región paraaórtica izquierda. Adenopatía del ligamento gastrohepático de 10 mm. Aumento de volumen de glándulas mamarias bilaterales, posiblemente en contexto de hormonoterapia.
IMPRESIÓN: Examen sin evidencias de tromboembolismo pulmonar reciente. Tromboembolismo pulmonar crónico, sin signos de hipertensión pulmonar evidentes. Oclusión de la vena subclavia derecha, con formación de colaterales. Discreto engrosamiento bronquial lobares y segmentario bilateral y pequeños nódulos centrolobulillares del lóbulo superior derecho y lóbulo medio que pueden estar en contexto inflamatoria infeccioso. Resto del examen sin cambios significativos.